Informe de TC de tórax

Hallazgos:
Vía aérea principal permeable. No se identifica imágenes de condensación ni nódulos pulmonares de carácter sospechoso. Superficies pleurales y pericardio sin alteraciones. Corazón de tamaño normal. Tenues calcificaciones en DA. Grandes vasos mediastínicos de calibre y trayecto conservados. No se observa linfonodos aumentados de tamaño. Esqueleto torácico sin lesiones destructivas o infiltrativas evidentes. Reservorio de quimioterapia en región pectoral derecha con extremo distal del catéter insinuado en aurícula derecha.

Impresión diagnóstica:
Estudio sin evidencias de diseminación secundaria. Ateromatosis de vasos coronarios.